TC DE TÓRAX
DESCRIPCIÓN DE HALLAZGOS: Tráquea y bronquios principales permeables y de calibre normal. En el parénquima pulmonar se observan algunas opacidades lineales de aspecto residual. No se observan masas ni nódulos pulmonares. Superficies pleurales normales. Grandes vasos de configuración y calibre normal. Ateromatosis aórtica. Dilatación de aurícula derecha. Electrodo marcapaso en ventrículo derecho. No se observan linfonodos hiliares o mediastínicos aumentados de tamaño. Lesiones focales hepáticas. Enfermedad degenerativa de columna dorsal.
IMPRESIÓN: Examen sin hallazgos sugerentes de la presencia de una neoplasia intratorácica.